TC DE TÓRAX

DESCRIPCIÓN DE HALLAZGOS:
Tráquea y bronquios principales permeables. No se observa nodulos pulmonares, Corazón y grandes vasos mediastínicos de calibre normal, permeables. No hay evidencias de adenopatías a nivel de mediastino. No se observa derrame pleural ni neumotórax. No se observa derrame pericárdico.

IMPRESIÓN:
Sin signos de extensión intratorácica de su enfermedad de base.